Informe de TC de tórax

Hallazgos:
Pigtail izquierdo en el aspecto basal posterior de la cavidad pleural del hemitórax izquierdo, bien posicionado. Leve a moderado derrame pleural ipsilateral, de menor cuantía respecto a estudio previo, con un espesor actual de 24 mm. Persistencia de las imágenes de condensación de aspecto atelectásico del campo pulmonar izquierdo, con atelectasia lobar inferior izquierda y lingular, observando sólo discreta reexpansión parcial al comparar con examen previo. Persisten las bandas atelectásicas del lóbulo superior derecho. Leve derrame pleural derecho y atelectasia subsegmentaria basales ipsilaterales, sin cambios significativos Se han agregado focos de opacidad de esmerilado en distribución predominante peribroncovascular en ambos lóbulos superiores, siendo algo más abundantes en el segmento apical de lóbulo superior derecho. Tráquea y bronquios principales permeables. Leve dilatación ventricular izquierda, sin cambios. Miocardio denso respecto a la densidad vascular, como signos de anemia. Leve derrame pericárdico, de discreto mayor espesor. Grandes vasos mediastínicos de calibre y trayecto conservados. Persisten linfonodos mediastínicos e hiliares bilaterales, con discreto aumento de tamaño. Resto del estudio sin cambios.

Impresión diagnóstica:
Han aparecido focos opacidad en vidrio esmerilado en ambos lóbulos superiores, que puede ser de origen inflamatorio- infeccioso o congestivo. Pigtail pleural izquierdo bien posicionado, con disminución del derrame pleural ipsilateral. Persiste el compromiso atelectásico pulmonar izquierdo, con discreta mayor expansión. Leve derrame pleural derecho, con atelectasias subsegmentarias basales ipsilaterales, sin cambios. Leve derrame pericárdico.